Descripción de hallazgos:
Árbol tráqueo-bronquial principal permeable. Grandes vasos mediastínicos de trayecto y calibre normal. Pulmones bien insuflados. Ha aumentado considerablemente el tamaño y el número de nódulos pulmonares, con predominio en los lóbulos inferiores. Presentan centro necrótico. Los mayores miden hasta 26mm. No se observa derrame pleural. No se observa linfonodos mediastínicos aumentados de tamaño. Corazón de tamaño normal. Derrame pericardico laminar. Dos nódulos tiroideos izquierdos, el mayor de ellos, de 18 x 22mm.

Impresión:
Aumento en numero y tamaño de los nódulos pulmonares bilaterales con el aspecto de implantes secundarios. Nódulos tiroideos izquierdos.